Informe de TC de tórax
Hallazgos: Examen con artefacto de movimiento, lo cual limita el rendimiento del examen. Árbol traqueo bronquial principal permeable, con presencia de impactación mucosa en bronquios segmentarios inferiores del lóbulo inferior izquierdo. Foco de condensación apical izquierdo, de aspecto cuneiforme, se observa demás otro pequeño foco a nivel de segmento inferior de língula. Derrame pleural bilateral, de mayor cuantía a derecha, que impresiona loculado en su aspecto superior, se asocian a dicho derrame atelectasias pasivas bilaterales de los segmentos inferiores, los cuales presentan captación heterogénea al medio de contraste. Derrame pericárdico leve. Vena yugular derecha con catéter venoso en su interior, presenta calibre aumentado y contenido hipodenso endoluminal, compatible con trombo. Vasos mediastínicos de trayecto y calibre conservados, el tronco de la arteria pulmonar mide 29 mm, la raíz de la aorta mide 36 mm, con presencia de placas ateromatosas cálcica. No se observan linfonodos aumentados de tamaño. No se observan lesiones óseas destructivas. Sonda naso - enteral con su extremo distal infradiafragmático.
Impresión diagnóstica: Condensación periférica apical izquierda, que impresiona corresponder a foco neumónico, si bien no se puede descartar infarto. Trombosis de la vena yugular derecha. Derrame pleural bilateral, que impresiona loculado en su aspecto apical a derecha. Captación heterogénea del parénquima pulmonar atelectásico, probablemente nódulos subyacentes. Derrame pericárdico leve. Ateromatosis aórtica.